Hallazgos:
Árbol traqueo-bronquial principal permeable. Pulmones sin imágenes de condensación ni nódulos. Superficies pleurales y pericardio sin alteraciones. Corazón de tamaño normal. Grandes vasos mediastínicos de trayecto y calibre normales. No se observa linfonodos mediastínicos aumentados de tamaño. Esqueleto torácico sin evidencia lesiones traumáticas ni destructivas. Pequeño foco de enostosis en arco posterior de la séptima costilla derecha. Disminución difusa de la densidad hepática, compatible con esteatosis.

Impresión:
Examen sin evidencia de diseminación de primario conocido en el tórax.